Tomografía computada de tórax

Hallazgos:
Examen técnicamente adecuado, con buena opacificación de la arteria pulmonar y sus ramas. No se observan defectos de llene en el árbol arterial pulmonar compatibles con trombos. Tronco de la arteria pulmonar de 24 mm de diámetro. Cámaras cardiacas de tamaño conservado, con relación VD/VI < 1. Calcificaciones coronarias y valvular aórtica. Aorta de calibre normal, permeable. Ateromatosis cálcica aórtica. No se observan linfonodos mediastínicos aumentados de tamaño. Superficies pleurales y pericardio sin alteraciones. Árbol traqueo-bronquial principal permeable. Escasas secreciones en bronquio fuente derecho. Pulmones hipoinsuflados. Opacidades en vidrio esmerilado y pequeños focos de relleno alveolar en el segmento superior y basal posterior y lateral del lóbulo inferior derecho. Tenues opacidades en vidrio esmerilado basales izquierdas, posiblemente por hipoinsuflación. Incidentalmente se observa aerobilia. Esqueleto torácico sin lesiones traumáticas ni infiltrativas evidentes.

Impresión diagnóstica:
Examen sin evidencias de tromboembolismo pulmonar. Focos de relleno alveolar y atenuación en vidrio esmerilado en lóbulo inferior derecho. Considerar origen inflamatorio-infeccioso. Se sugiere controlar. Ateromatosis cálcica aorto-coronaria. Aerobilia.